Tomografía computada de tórax

Descripción de hallazgos:
Tráquea y bronquios principales permeables. Ha disminuido el derrame pleural, actualmente leve a moderado, con resolución del lóbulo en la región anterolateral y de menor tamaño uno posterosuperior. El tubo de drenaje ingresa por la región basal y pasa por el espesor del derrame en la región inferior y posterior. Persiste una atelectasia parcial del lóbulo inferior derecho y del segmento medial del lóbulo medio. Engrosamiento septal liso, principalmente en el lóbulo medio. Mínimo derrame pleural izquierdo. Marcada disminución de la cantidad de líquido y gas del mediastino anterior en correspondencia con la instalación de catéter y tubo de drenaje a este nivel. Se observa una pequeña colección líquida pericárdica derecha de 30 x 20 mm. Persisten colecciones predominantemente líquidas en el mediastino superior, con paredes mejor definidas, que se relacionan y posiblemente comunican con una colección cervical. Grandes vasos mediastínicos permeables y de calibre normal. Corazón de tamaño normal. Ha disminuido levemente el derrame pericárdico. Catéter central derecho con extremo en vena cava superior. Han aparecido de leve enfisema partes blandas de la pared torácica a derecha. Persiste leve enfisema de partes blandas cervical inferior. Resto del estudio sin cambios significativos.

Impresión diagnóstica:
Importante disminución de la cantidad de líquido gas del mediastino anterior, con pequeña colección líquida pericárdica derecha. Colecciones del mediastino superior persistentes y mejor definidas en este estudio. Disminución del derrame pleural derecho loculado. Leve enfisema de partes blandas de la pared torácica derecha. Resto del estudio sin cambios significativos.